Tomografía computada de tórax
Hallazgos: Tráquea y bronquios principales permeables. No se observan imágenes de condensación. Nódulos pulmonares en segmento apical y anterior del lóbulo superior derecho, sin cambios (imagen 36, 42, 69). Los nódulos sólidos descritos a nivel del segmento lateral del lóbulo medio y segmento basal anterior del lóbulo inferior derecho, permanecen estables (imagen 97 y 99). El nódulo sólido subpleural del segmento basal posterior del lóbulo inferior derecho, está estable en 4 mm (imagen 133). La imagen poligonal del segmento basal ántero-medial del lóbulo inferior izquierdo permanece estable (imagen 129). Nódulo pulmonar de 3 mm en segmento apical del lóbulo superior derecho (imagen 38), sin cambios. Pequeño quiste pulmonar aislado de 7 mm en lóbulo superior derecho. Superficies pleurales y pericardio sin alteraciones. Corazón de tamaño normal. Calcificaciones valvulares aórticas. Grandes vasos mediastínicos de calibre y trayecto conservado. Linfonodos mediastínicos, sin cambios respecto a estudio previo. No se observan lesiones óseas destructivas en esqueleto torácico. Reservorio subcutáneo anterior derecho con catéter con extremo en vena cava superior.
Impresión: Pequeños nodulos pulmonares estables en tamaño.